TC de tórax

Descripción de hallazgos:
Examen con artefacto por movimiento respiratorio y cardíaco, buena opacificación de la arteria pulmonar y sus ramas segmentarias. No se observa defectos de llene en el árbol arterial pulmonar compatibles con trombos. Tronco de la arteria pulmonar de 23 mm de diámetro. Cámaras cardiacas de tamaño conservado, con relación VD/VI < 1. Ateromatosis calcificada de aorta y arterias coronarias. Como variante anatómica, las arterias carótidas comunes nacen del tronco arterial braquiocefálico. Adenopatías retrotraqueales de hasta 8 mm. Superficies pleurales y pericardio sin alteraciones. Árbol traqueo-bronquial principal permeable. Pulmones adecuadamente insuflados, sin imágenes de condensación ni nódulos sospechosos. Opacidad pulmonar periférica basal anteromedial del lóbulo inferior izquierdo. Esqueleto torácico sin lesiones traumáticas ni infiltrativas evidentes. Tiroides heterogénea.

Impresión:
Examen sin evidencias de tromboembolismo pulmonar. Opacidad pulmonar del lóbulo inferior izquierdo que pudiese corresponder a una condensación- atelectasia. Adenopatías retrotraqueales. Ateromatosis aortocoronaria.